Informe de TC de tórax
Hallazgos: Tráquea y bronquios principales permeables. Densidades lineales irregulares de aspecto residual en el LSI asociadas a bronquiectasias quísticas y varicosas. Imágenes similares se observan en el lóbulo inferior derecho. Enfisema centrolobulillar en el lóbulo superior izquierdo. Nódulos pulmonares bilaterales, alguno de los cuales han aumentado de tamaño con respecto al control previo de marzo de 2015. Como ejemplo: nódulo del segmento anterior de LSD de 4 mm (imagen 63), nódulo de 5 mm en el segmento anterior de LSI (imagen 72), nódulo de 7 mm en el segmento anterior de LSI (imagen 79). Estructuras vasculares mediastínicas de trayecto y normales. No se observa linfonodos mediastínicos aumentados de tamaño. Corazón de tamaño normal. Catéter delimitada de 11 hasta estar en tronco venoso braquiocefálico izquierdo.
Impresión: Aumento de tamaño de algunos nódulos pulmonares, compatibles con metástasis.